TC de tórax
Hallazgos: Engrosamiento de la pared traqueal en la región subglótica con estenosis de 2,8 cm de largo, que alcanza un diámetro de 14 x 9 mm en su región más estrecha. Este engrosamiento se extiende hasta la región de la carina, y compromete circunferencialmente la pared. Los bronquios principales y segmentarios se observan de calibre normal, permeables, sin engrosamientos parietales. Leve cantidad de secreciones bronquiales y en la tráquea. En el parénquima pulmonar destaca una condensación en la língula, adyacente a la cisura, asociado a atelectasia, leve retracción de la cisura y una adenopatía a este nivel. Pequeñas opacidades nodulares en vidrio esmerilado adyacente a la condensación descrita. Tenue opacidades de vidrio esmerilado en ambos lóbulos inferiores. No se observa derrame pleural. Grandes vasos de trayecto y calibre conservado. Corazón de tamaño normal. Pericardio sin alteraciones. Linfonodos hiliares y mediastínicos de tamaño normal. Bazo levemente aumentado de tamaño
Impresión: Engrosamiento de la pared traqueal asociado a estenosis subglótica. Pequeño foco de condensación con atelectasia en el lóbulo superior izquierdo y opacidades de aspecto inflamatorio en los lóbulos inferiores.